DESCRIPCIÓN DE HALLAZGOS: Se logra adecuado contraste a nivel de arteria pulmonar y ramas segmentarias. No se observan defectos de llene sugerentes de trombos. Arteria pulmonar de calibre normal, mide 29 mm a nivel de la bifurcación. Cámaras cardiacas de tamaño normal, sin desviación de septo y con relación VD/VI menor a 1. Grandes vasos mediastínicos de trayecto y calibre normal. Ateromatosis aórtica. Árbol tráqueo-bronquial principal permeable. Opacidades en vidrio esmerilado bilaterales de morfología redondeada, con predominio periférico y basal. No se observan nódulos sospechosos. Superficies pleurales y pericardio sin alteraciones. No se observa derrame pleural. Adenopatías paratraqueal inferior derecha y paraaórticas de hasta 11 mm. Aumento de densidad difusa de los cuerpos vertebrales visibles, con disminución de altura del cuerpo vertebral T7.
IMPRESIÓN: Examen negativo para tromboembolismo pulmonar. Hallazgos altamente sospechosos de neumonía COVID 19, patrón típico. Aumento de densidad de los cuerpos vertebrales visibles, asociado a disminución de altura del cuerpo vertebral C7.